Tomografía computada de tórax
Hallazgos: Tráquea y bronquios principales permeables. Pulmones adecuadamente insuflados. Finas bandas atelectásicas y leves opacidades reticulares subpleurales asociadas a pequeñas bronquiectasias por tracción en el segmento anterior del lóbulo superior derecho. No se observan condensaciones ni nódulos pulmonares de aspecto sospechoso. Superficies pleurales sin alteraciones. Corazón de tamaño normal. No se identifica derrame pericardico. Grandes vasos mediastínicos de trayecto y calibre normales. Linfonodos mediastínicos, hiliares y axilares de tamaño normal. Esqueleto torácico sin lesiones traumáticas ni infiltrativas evidentes. Cateter de quimioterapia en la región pectoral derecha, con extremo distal en vena cava superior. Expansor tisular subcutáneo en la región pectoral derecha.
Impresión diagnóstica: Examen sin evidencia de diseminación torácica. Hallazgos compatibles con secuelas de neumonitis actinica en el LSD.